Antecedentes clínicos de neumonitis por hipersensibilidad. Se dispone de tomografía computada del 16 de abril de 2019 para comparar. Hallazgos. Tráquea y bronquios de calibre normal, permeables. Resolución completa de focos parcheados en vidrio esmerilado bilaterales. Persiste banda atelectásica basal lateral del lóbulo inferior derecho. Opacidades en vidrio esmerilado en el lóbulo superior izquierdo, posiblemente residuales de focos de relleno alveolar vistos en examen previo. No se han agregado áreas de condensación ni lesiones nodulares pulmonares. Discreto engrosamiento intersticial periférico bilateral liso, de predominio superior. Leve enfisema paraseptal en lóbulos superiores. Derrame pleural laminar bilateral. Corazón y vasos del mediastino sin cambios. Bocio difuso con extensión intratorácica. No se han agregado adenopatías en mediastino. Marcapaso bicameral con electrodos sin variación de posición. Cambios degenerativos y desviación dextroconvexa la columna dorsal, con acuñamiento anterior de múltiples cuerpos vertebrales dorsales. No se han agregado lesiones óseas destructivas. Cerclajes esternales continuos.

Impresión diagnóstica:
Resolución de los focos parcheados en vidrio esmerilado bilaterales y del derrame pleural. Algunos signos de edema pulmonar. Resto sin variación.